Hallazgos: Examen espirado y con artefacto de movimiento respiratorio. Leve ascenso del hemidiafragma izquierdo. Árbol traqueo-bronquial principal permeable. Tubo traqueal a 35 mm de la carina. Atelectasia cicatrizal completa del LSI y parcial del LSD, asociadas a bronquiectasias con contenido aéreo y bronquiolectasias. Ha aumentado el derrame bilateral y la atelectasia pasiva de los lóbulos inferiores. Al leve engrosamiento septal liso bilateral descrito se han agregado nuevas opacidades en vidrio esmerilado mal definidas principalmente del lóbulo medio y segmento basal lateral del LID.. Corazón de tamaño normal. Pericardio sin alteraciones. Moderada calcificación de la válvula aortica. Grandes vasos mediastínicos de calibre y trayecto normales. Ateromatosis calcificada aórtica. Calcificaciones valvulares aórtica y del anillo mitral. No se observa linfonodos mediastínicos ni hiliares aumentados de tamaño. Esqueleto torácico sin lesiones destructivas ni infiltrativas evidentes. Catéter venoso central derecho, sin cambios de posición.
Impresión: Aumento de atelectasia pasiva de lóbulos inferiores y del derrame pleural bilateral, de moderada cuantía a derecha. Aparición de algunas opacidades en vidrio esmerilado mal definidas en el pulmón derecho, posiblemente de origen inflamatorio-infeccioso. Esclerosis cálcica de la válvula aortica. Resto del examen sin variaciones significativas.